Tomografía computada de tórax
Hallazgos: Árbol traqueo-bronquial principal permeable. Imágenes de engrosamiento intersticial con patrón reticular, de predominio periférico y basal, asociado a bronquiectasias por tracción y áreas en panal mayor hacia las bases pulmonares. Superficies pleurales y pericardio sin alteraciones. Esófago dilatado, con contenido aéreo. Corazón de tamaño normal. Grandes vasos mediastínicos de trayecto y calibre normales. Aorta con algunas calcificaciones parietales en arco aórtico y aorta descendente. No se observan linfonodos mediastínicos aumentados de tamaño. Hemangioma en cuerpo vertebral de T4. En cortes de abdomen superior se observa dilatación del ángulo colónico izquierdo, con abundante contenido estercoráceo.
Impresión diagnóstica: Enfermedad pulmonar difusa , patrón consistente con UIP. Dilatación de asas de colon con abundante contenido estercoráceo. Dilatación esofágica.